Antecedentes clínicos: Adenopatías en estudio.
Hallazgos: Tráquea y bronquios principales permeables. Estructuras vasculares mediastínicas de trayecto y calibre normal. No se observa linfonodos mediastínicos, hiliares ni axilares aumentados de tamaño. Corazón tamaño normal. Pericardio fino. Nódulo sólido de 5 mm de diámetro en el lóbulo inferior izquierdo (imagen 126). Nódulo sólido de 4 mm de diámetro en lóbulo superior derecho (imagen 121). Nódulo sólido para cisural de 4 mm de diámetro en el lóbulo superior derecho (imagen 127), con aspecto de linfonodo intrapulmonar.
Impresión diagnóstica: Sin evidencia de adenopatías intratorácicas. Pequeños nódulos pulmonares de naturaleza indeterminada.